DESCRIPCIÓN DE HALLAZGOS:
Vía aérea central permeable. No se observa focos de condensación ni nódulos sospechosos. Superficies pleurales sin alteraciones. Corazón de tamaño normal. No se observa derrame pericárdico. No se observa adenopatías mediastínicas ni axilares. Grandes vasos mediastínicos de trayecto calibre normales. Tejido tímico en mediastino anterior. No se visualiza la glándula tiroides. Burbuja de gas posiblemente residuales postquirúrgicas en los músculos cervicales anteriores. Lesión nodular sólida en el lecho tiroideo a derecha de 14 x 7 mm, adyacente a la pared lateral de la tráquea. No se observa lesiones óseas destructivas. Disminución de la densidad hepática forma difusa.

IMPRESIÓN DIAGNÓSTICA:
Examen sin evidencia de diseminación torácica. Nódulo sólido en el lecho tiroideo a derecha, que puede corresponder remanente tiroideo o recidiva local. Esteatosis hepática difusa.